TC de tórax

Descripción de hallazgos:
Pulmones hipoinsuflados y con artefacto de movimiento respiratorio, lo que altera la calidad de las imágenes. Tubo endotraqueal con extremo distal a 2,5 cm de la carina. Atelectasia del lóbulo inferior izquierdo, casi completa del lóbulo inferior derecho y del lóbulo medio y fenómenos hipoventilatorios de los segmentos posteriores de los lóbulos superiores. Focos de relleno alveolar parcheados en el segmento anterior del lóbulo superior izquierdo. No se observa neumotórax. Derrame pleural moderado bilateral, de predominio izquierdo, sin signos de organización. Linfonodos paratraqueales inferiores hasta 10 mm, algunos de ellos calcificados. Linfoadenopatías paraaórticas y subaórticas de hasta 13 mm. Ateromatosis cálcica del cayado aórtico, vasos supraaórticos, aorta descendente y nacimiento del tronco celíaco y arteria mesentérica superior. Grandes vasos mediastínicos permeables. Corazón aumentado de tamaño. No se observa derrame pericárdico. Calcificaciones coronarias. Catéter venoso central epicutáneo derecho, con extremo distal en la vena cava superior. Sonda enteral con extremo distal en cámara gástrica. Esqueleto torácico visible, sin alteraciones infiltrativas. Glándula tiroides heterogénea, algo aumentada de tamaño.

Impresión:
Derrame pleural moderado bilateral, de predominio izquierdo. Atelectasias bibasales y parcial de lóbulos superiores. Focos de relleno alveolar en el lóbulo superior izquierdo. Linfoadenopatías paraaórticas y subaórticas, inespecíficas. Ateromatosis aórtica, coronaria y de vasos supraaórticos.